Tomografía computada de tórax

Hallazgos:
Pequeño traqueocele derecho de 11 mm de diámetro. Árbol tráqueo-bronquial principal permeable, con algunas bronquiectasias por tracción. Opacidades reticulares periféricas, asociado a leve aumento de densidad en vidrio esmerilado y escasas áreas de panal hacia los segmentos basales y algunas zonas de atrapamiento aéreo. Estas alteraciones no tienen predominio definido y respetan los senos costofrenicos posteriores. No se observa focos de condensación pulmonar. No hay evidencia de derrame pleural ni neumotórax. No se observan linfonodos mediastínicos aumentados de tamaño. Corazón de tamaño normal, sin derrame pericárdico Aorta elongada. Calcificaciones parietales aorticas y coronarias. Hernia hiatal gigante con ascenso de parte del cuerpo y fondo gástrico al tórax. Espondilosis y acentuación de la cifosis dorsal.

Impresión:
Signos de enfermedad pulmonar intersticial difusa, con hallazgos de leve fibrosis, sin características de UIP. Dada su distribución y atrapamiento aéreo puede corresponder a una neumonitis por hipersensibilidad crónica. Ateromatosis cálcica aortica y coronaria. Hernia hiatal gigante.